DESCRIPCIÓN DE HALLAZGOS: Pulmones adecuadamente insuflados. Algunas pequeñas imágenes de enfisema pareseptal apical derecho. Cuatro pequeños nódulos de hasta 4 mm en ambos lóbulos inferiores. No se observan imágenes de condensación. No se observan linfonodos mediastínicos aumentados de tamaño. Cámaras cardíacas de tamaño normal.
IMPRESIÓN: Pequeños nódulos pulmonares en lóbulos inferiores de carácter indeterminado.